INFORME DE TC DE TÓRAX

DESCRIPCIÓN DE HALLAZGOS:
Árbol tráqueo-bronquial principal permeable. Leve engrosamiento parietal bronquial. Grandes vasos mediastínicos de trayecto normal. Aorta ascendente de 34mm, descendente de 24mm y tronco de arteria pulmonar de 32mm. Calcificaciones parietales en arco aórtico y arterias coronarias. Pulmones bien insuflados, sin imágenes de condensación. Bula de 23mm de diámetro en segmento medial LII. Opacidades centrolobulillares en los lóbulos superiores, compatibles con bronquiolitis respiratoria en relación a hábito tabáquico. Nódulo de 4mm con calcificación densa en segmento apicoposterior. (imagen 70), nódulo sólido subpleural de 6 mm en segmento inferior língula (imagen 249). No se observa derrame pleural. No se observan linfonodos mediastínicos aumentados de tamaño. Corazón de tamaño normal. Espondilosis dorsal

IMPRESIÓN:
Nódulo lingular de naturaleza indeterminada. Nódulo calcificado LSI de características benignas. Signos sugerentes de bronquiolitis respiratoria. Aumento de calibre de arteria pulmonar. Ateromatosis calcica aortica y coronaria.